Informe de TC de tórax
Hallazgos: Árbol traqueo-bronquial principal permeable. Tubo traqueal con extremo distal en bronquio fuente izquierdo. Atelectasia parcial de los lóbulos inferiores, mayor el izquierdo. Disminución de tamaño del foco de condensación del lóbulo superior derecho. Persiste el foco de condensación adyacente a la cisura menor y han aparecido pequeños focos de condensación en el segmento apicoposterior del lóbulo superior izquierdo. Leve derrame pleural bilateral. No se observa neumotórax. Corazón aumentado de tamaño por leve dilatación de las cámaras izquierdas, no se observa derrame pericárdico. Calcificaciones coronarias y en el plano valvular aórtico. Stent en arteria coronaria derecha. Persiste la dilatación del tronco de la arteria pulmonar, actualmente mide 34 mm. Ateromatosis aórtica, con placas no calcificadas ulceradas en arco distal y aorta descendente. Dispositivo marcapasos en el tejido subcutáneo de la región pectoral izquierda, con extremos distales de electrodos en orejuela derecha, pared septal del VD y pared lateral del VI a través del seno coronario. Catéter venoso central yugular derecho y catéter periférico derecho con extremos distales en vena cava superior. Adenopatías paratraqueales inferiores derechas de hasta 13 mm. No se observan lesiones óseas de aspecto agresivo. Sonda avanzada hasta estómago.
Impresión: Intubación monobronquial izquierda. Disminución de la condensación en el lóbulo superior derecho. Condensación adyacente a la cisura menor, sin cambios y nuevos pequeños focos de condensación en el lóbulo superior izquierdo. Leve derrame pleural bilateral. Atelectasia de lóbulos inferiores. Resto del estudio sin variación significativa.